TOMOGRAFÍA COMPUTADA DE TÓRAX
DESCRIPCIÓN DE HALLAZGOS: Árbol Traqueo-bronquial principal permeable. No se identifican imágenes de condensación. No se observan nódulos pulmonares sospechosos. Opacidad nodular de morfología triangular, adosada a la cisura menor de 3 mm (imagen 160) con el aspecto de un linfonodo intrapulmonar. Grandes vasos mediastínicos de calibre y trayecto normales. Superficies pleurales y pericardio sin alteraciones. No se observan linfonodos mediastínicos aumentados de tamaño. Esqueleto torácico sin lesiones de aspecto infiltrativo ni destructiva evidentes. Lesión nodular irregular en el plano glandular mamario izquierdo de aspecto neoplásico, acorde con antecedente de referencia. Asocia la presencia de un linfonodo axilar ipsilateral que muestra pérdida de su morfología normal y mide hasta 13 mm.
IMPRESIÓN DIAGNÓSTICA: Lesión nodular mamaria izquierda de aspecto neoplásico, asociada a la presencia de una adenopatía axilar ipsilateral.